Tomografía computada de tórax

Hallazgos:
Examen técnicamente adecuado, con buena opacificación de la arteria pulmonar y sus ramas. No se observan defectos de llene en el árbol arterial pulmonar compatibles con trombos. Tronco de la arteria pulmonar de 25 mm de diámetro. Cámaras cardiacas de tamaño conservado, con relación VD/VI < 1. Grandes vasos mediastínicos de calibre y trayecto normales. No se observan linfonodos mediastínicos aumentados de tamaño. Superficies pleurales y pericardio sin alteraciones. Árbol traqueo-bronquial principal permeable, con bronquiectasias cilíndricas en el lóbulo medio y bronquiolectasias por tracción en el segmento basal lateral del lóbulo inferior izquierdo. En el lóbulo medio se asocian a opacidades nodulares en árbol en brote. Mínimo enfisema paraseptal en el segmento superior del lóbulo inferior izquierdo. No se observan focos de condensación ni nódulos de carácter sospechoso. Bandas atelectásicas subsegmentarias en lóbulo medio, língula y segmentos basales de ambos lóbulos inferiores. Esqueleto torácico sin lesiones traumáticas ni infiltrativas evidentes.

Impresión:
Examen sin evidencias de tromboembolismo pulmonar. Bronquiectasias en el lóbulo medio, con opacidades nodulares que podrían reflejar sobreinfección. Controlar. Mínimo enfisema pulmonar.